TC de tórax

Hallazgos:
Árbol traqueo-bronquial principal permeable. Atelectasias bibasales subsegmentarias de mayor cuantía a derecha. No se identifican imágenes de condensación. Nódulo de 6 mm en el segmento basal posterior de LII. Imagen quística de 6 mm en el lóbulo medio. Superficies pleurales y pericardio sin alteraciones. Corazón de tamaño normal. Grandes vasos mediastínicos de trayecto y calibre normales. Ateromatosis cálcica aortocoronaria. No se observan linfonodos mediastínicos aumentados de tamaño. Fractura no desplazada del 6to arco costal derecho.

Impresión:
Fractura no desplazada del 6to arco costal derecho. Nódulo de 6 mm en lóbulo inferior izquierdo de naturaleza indeterminada. Controlar. Ateromatosis aortocoronaria.